Informe de TC de tórax
Descripción de hallazgos: Traquea y bronquios principales permeables. Engrosamiento de las paredes bronquiales bilateral. Focos de relleno alveolar periféricos en los lóbulos inferiores. Enfisema pulmonar paraseptal y centrolobulillar bilateral. No se observa derrame pleural ni neumotórax. Calcificación puntiforme pleural basal derecha. Grandes vasos mediastínicos de calibre conservado y permeables. Corazón sin cambios. Numerosos adenopatías cervicales inferiores, axilares, paratraqueales superiores, inferiores bilaterales, prevasculares, en cadena mamaria, de pared torácica posterior e hiliares derechas. En la región paravertebral derecha ha aparecido una masa de partes blandas bien delimitada, homogénea, que realza con el medio de contraste, de un espesor máximo de aproximadamente 18 mm, con una extensión craneocaudal de 5 - 6 cuerpos vertebrales. Adenopatías abdominales. Bazo aumentado de tamaño, mide 15 cm de diámetro anteroposterior.
Impresión: Adenopatías mediastinicas, cervicales inferiores y axilares que sugieren una recidiva de su enfermedad. Masas de partes blandas paravertebral derecha que pueden corresponder a focos de tejido linfomatoso. Pequeños focos de condensación en los lóbulos inferiores. Enfisema pulmonar. /addendum 17-Oct-13 Addendum creado por [NOMBRE] Addendum: Las lesiones paravertebrales descritas podrían corresponder también a hematopoyesis extramedular.